Informe de TC de tórax
Descripción de hallazgos: Traquea y bronquios principales permeables. Tubo oro-traqueal con extremo distal a 33mm de carina. Se observa extensa área de atenuación en vidrio esmerilado bilateral simétrico que compromete casi la totalidad el pulmón, asociado a zonas de relleno alveolar en los segmentos basales posteriores de forma bilateral, y a escaso engrosamiento septal hacia los ápices pulmonares. Se observa leve derrame pleural izquierdo. Corazón de aumentado de tamaño con múltiples elementos quirúrgicos de revascularización miocárdica. Puentes aortocoronarios permeables, No hay derrame pericardico. Se observa leve edema del tejido adiposo del mediastino superior y algunas adenopatias paratraqueales derechas. No se observan colecciones. Múltiples suturas metálicas en esternón, el cual presenta perdida de su morfología y arquitectura normal, con zonas de discontinuidad de su cortical, cambios que podrían estar en contexto de cirugías recientes. Incidentalmente se observan signos de daño hepático crónico y ascitis en ubicación perihepática y periesplénica.
Impresión diagnóstica: Los hallazgos descritos son compatibles con un SDRA. No se observa signos sugerentes de mediastinitis.